Informe de TC de tórax
Descripción de hallazgos: En el terrritorio vascular pulmonar no se observan defectos de llene que sugieran trombo emboismo. El tronco de la arteria pulmonar mide 29 mm. Corazón de tamaño normal. La región ventrículo derecho - ventrículo izquierdo es menor de 1. Linfonodos hiliares y mediastínicos de tamaño normal. Aorta torácia de calibre conservado. Placa de ateroma calcificada en la pared aórtica y arterias coronarias. Hernia hiatal por deslizamiento. Leve derrame pleural bilateral. Condensación y atelectasia de los lóbulos inferiores, asociado al derrame, levemente mayor a izquierda. No se observan nódulos sospechosos. Pequeño foco de vidrio esmerilado periférico en le lóbulo superior derecho, inespecífico.
Impresión: Examen sin hallazgos sugerentes de trombo embolismo pulmonar. Leve derrame pleural bilateral. Condensación y atelectasia de los lóbulos inferior, asociado al derrame. Hernia hiatal por deslizamiento.